Tomografía computada de tórax
Descripción de hallazgos: Tráquea y bronquios principales permeables. Moderado derrame pleural derecho y leve izquierdo, a derecha con componente cisural, con atelectasia de los segmentos posteriores de lóbulo superior e inferior derecho y del inferior izquierdo. No se observan adenopatías mediastínicas, hiliares ni parietales. Grandes vasos mediastínicos de calibre normal, permeables. La arteria pulmonar mide 23 mm. No se observan defectos de llene sugerentes de trombos en este estudio no angiográfico. Corazón de tamaño normal. Mínima cantidad de líquido pericárdico. No se observa neumotórax. Estructura ósea sin hallazgos de relevancia que consignar.
Impresión diagnóstica: Derrame pleural bilateral, de mayor cantidad a derecha.